Hallazgos: Árbol traqueo-bronquial principal permeable. No se observa focos de condensación. Nódulos pulmonares (imágenes 44, 111 y 113) sin cambios de tamaño en comparación a examen previo. No han aparecido nuevos nódulos. Atelectasias subsegmentarias en el lóbulo inferior izquierdo. Pleura y pericardio de aspecto normal. Corazón de tamaño normal. Grandes vasos mediastínicos de trayecto y calibre conservado. Linfonodos mediastínicos e hiliares de aspecto normal. Acuñamiento anterior del cuerpo vertebral D3. Esqueleto torácico sin lesiones infiltrativas evidentes.
Impresión: Nódulos pulmonares sin cambios. Acuñamiento anterior del cuerpo vertebral D3.